Hallazgos: Se ha instalado un catéter de drenaje pleural izquierdo. Ha disminuido el derrame pleural, actualmente es leve, con componente intra cisural. Ha regresado casi completamente la condensación y atelectasia en el pulmón izquierdo. No se observan masas o nódulos sospechosos en su espesor. En el hemitórax derecho no se observan cambios. Persiste la masa mediastínica y las adenopatías visibles en estudio anterior. Corazón y grandes vasos sin variaciones. Leve derrame pericárdico.